Tomografía computada de tórax
Descripción de hallazgos: Tráquea y bronquios principales permeables. Atelectasia cicatricial y bronquiectasias arrosariadas en el segmento apicoposterior izquierdo de contorno bien circunscrito. Similar a hallazgo es visible el segmento superior del lóbulo inferior izquierdo En la periferia lóbulo inferior derecho se observan pequeños focos de engrosamiento bronquial y quistes periféricos asociado a leve aumento atenuación en vidrio esmerilado. Leves cambios cicatriciales apicales derechos. Opacidad nodular de 7 mm localizada en el segmento apical del lóbulo superior derecho (Imagen 52) Nódulo mixto de 3 mm localizado en el segmento basal posterior del lóbulo inferior derecho (Imagen 153). No se observa derrame pleural. Pericardio sin alteraciones. Corazón de tamaño normal. Grandes vasos mediastínicos de calibre conservado. Ateromatosis parcialmente calcificada del arco aórtico, aorta descendente y origen de los vasos supraaórticos. Linfonodos mediastínicos de tamaño conservado. No se observan lesiones óseas traumáticas ni destructivas. Cambios quirúrgicos en la mama izquierda.
Impresión diagnóstica: Los hallazgos anteriormente descritos en el LSI pueden estar en contexto de fibrosis pulmonar inducida por radiación. Leves cambios fibrosos focales en la periferia del lóbulo inferior derecho. Ateromatosis aórtica.